Descripción de hallazgos: No han aparecido nódulos pulmonares sospechosos ni imágenes de condensación. La adenopatía paracardíaca derecha han disminuido de tamaño, está última mide actualmente 5 mm en su eje menor (previo 6 mm). Las adenopatías axilares derechas han aumentado de tamaño, la mayor de ellas a derecha mide 20 mm (previo 17 mm). No han aparecido adenopatías hiliares ni tampoco se observa adenopatías en cadenas mamarias en este control. No se observa derrame pleural ni pericárdico. Árbol traqueo-bronquial principal permeable. Grandes vasos mediastínicos de trayecto y calibre normal. Corazón de tamaño normal. No se identifica lesiones óseas traumáticas ni destructivas en esqueleto torácico. Reservorio de quimioterapia pectoral derecho con extremo de catéter en vena cava superior. Pequeña hernia hiatal por deslizamiento.
Impresión: Aumento de tamaño de adenopatías axilares derechas y leve disminución de tamaño de adenopatías paracardíacas derechas. Resto del estudio sin variaciones.